Tomografía computada de tórax

Hallazgos:
Árbol traqueo-bronquial principal permeable. Moderado enfisema centrolobulillar difuso de predominio derecho. Nódulos sólidos, uno de 4 mm el segmento superior del lóbulo inferior derecho (imagen 86) y otro de 3 mm en el segmento superior del LII (imagen 74). Pequeños nódulos calcificados bilaterales. Superficies pleurales y pericardio sin alteraciones. Corazón de tamaño normal. Grandes vasos mediastínicos de trayecto y calibre normales. No se observan linfonodos mediastínicos aumentados de tamaño. Ganglio calcificado de 9 mm hiliar derecho. Tiroides de aspecto normal. Esqueleto torácico sin lesiones traumáticas ni infiltrativas evidentes.

Impresión:
Nódulos sólidos de aspecto indeterminado. Enfisema centrolobulillar.